Hallazgos:
Aorta torácica de calibre y trayecto normales, permeables, sin imágenes espontáneamente hiperdensas, flap de disección ni imágenes que sugieran úlcera penetrante. Presenta algunas placas aisladas de ateroma calcificadas parietales. Origen de los troncos supraaórticos, tronco celiaco, arteria mesentérica superior y arterias renales sin alteraciones. Existe un tronco común a nivel del hiato aórtico de donde se originan las arterias frénicas. Tronco de la arteria pulmonar de calibre normal. Corazón de tamaño normal. Calcificaciones en arterias coronarias., las que presentan un origen normal. No se observa derrame pericárdico. Linfonodos mediastínicos de tamaño normal, con algunos calcificados en la región paratraqueal superior derecha. Vía aérea central permeable. No se observan imágenes de condensación. Bronquiectasias quísticas en el segmento superior del lóbulo inferior derecho que reciben iirigación sistémica dependiente de las arterias bronquiales y frénica derecha. No se observa derrame pleural ni neumotórax.

Impresión:
Examen sin evidencias de síndrome aórtico agudo. Bronquiectasias quísticas en lóbulo inferior derecho con irrigación sistémica bronquial y frénica. Ateromatosis cálcica aórtica y de arterias coronarias.